INFORME DE TC DE TÓRAX

HALLAZGOS:
Vía aérea principal permeable. No se observa focos de condensación ni nódulos pulmonares. Engrosamiento septal liso pulmonar bilateral de predominio superior. Derrame pleural laminar bilateral. Grandes vasos mediastínicos permeables y de calibre conservado. Corazón de tamaño normal, no se observa derrame pericárdico. Linfonodos mediastínicos normales. Catéter yugular derecho extremo distal en vena cava superior. Esqueleto torácico sin lesiones de aspecto agresivo.

IMPRESIÓN:
Engrosamiento septal bilateral, inespecífico. Entre los diagnósticos diferenciales considerar infección viral y edema pulmonar.